INFORME DE TC DE TÓRAX
DESCRIPCIÓN DE HALLAZGOS: Árbol tráqueo-bronquial principal permeable. Grandes vasos mediastínicos de calibre conservado. Arco aortico situado a la derecha de la traquea. La arteria subclavia izquierda cruza hacia la izquierda por detrás de esófago. Pulmones bien insuflados, sin sombras de condensación ni nódulos. No se observa derrame pleural. No se observa linfonodos mediastínicos aumentados de tamaño. Corazón de tamaño normal.
IMPRESIÓN: Arco aortico a derecha, asociado a arteria subclavia izquierda aberrante.